Tomografía computada de tórax

Hallazgos:
Tráquea y vía aérea principal permeable. Campos pulmonares sin imágenes de condensación ni nódulos sospechosos. Opacidades reticulares en ambas regiones pulmonares posteriores, que pueden deberse al decúbito. Grandes vasos mediastínicos de calibre normal. Como variante anatómica la arteria carótida común izquierda nace junto al tronco braquiocefálico. No se identifican linfonodos mediastínicos aumentados de tamaño. Corazón de tamaño normal. Superficies pleurales y pericárdicas sin alteraciones. No se identifica derrame pleural ni neumotórax. Esqueleto torácico sin evidencias de lesiones traumáticas ni infiltrativas. Nódulo tiroideo hipodenso izquierdo de 8.8 mm. Masa de mama derecha de contornos bien definidos, de 5 cm, heterogénea, con áreas hipodensas, aparentemente quísticas.

Impresión diagnóstica:
Nódulo tiroideo izquierdo. Masa de mama derecha.